TC de tórax

Descripción de hallazgos:
Árbol tráqueo-bronquial principal permeable. No se observa focos de condensación. Enfisema centroacinar y paraseptal de predominio en lóbulos superiores. Engrosamiento septal intralobulillar de predominio periférico y bibasal asociado a bronquiectasias y bronquiolectasias por tracción y tenue vidrio esmerilado. No se identifica panal como rasgo predominante y no se observa cambios significativos respecto al estudio previo. Nódulo pulmonar sólido de 5 mm en el segmento anterior del lóbulo superior derecho, estable desde 2013. No se observa nódulos sospechosos. Corazón aumentado de tamaño. Dilatación de la aorta descendente torácica hasta 36 mm. Restantes vasos mediastínicos de calibre y trayecto normales. Placas calcificadas aórticas y de arterias coronarias. Cambios de cirugía de revascularización miocárdica. Tronco de la arteria pulmonar de calibre normal. No se observa derrame pleural ni derrame pericárdico. Linfonodos paratraqueales inferiores derechos de hasta 12 mm, estables. Pequeña hernia hiatal por deslizamiento y leve dilatación del esófago distal. Suturas metálicas de esternotomía. No se observa lesiones óseas destructivas. Calcificaciones en arteria esplénica.

Impresión diagnóstica:
Enfermedad pulmonar intersticial difusa con fibrosis y enfisema pulmonar, estable. Cardiomegalia. Ateromatosis aortocoronaria. Pequeñas adenopatías mediastínicas, estables. Hernia hiatal.